TC DE TÓRAX
HALLAZGOS: Vía aérea principal permeable. Traqueostomía, posicionada a 64 mm de la carina. En el tercio medio de la tráquea, distal a la traqueostomía se observa una imagen irregular que protruye hacia el lumen. Material de sutura apical en el pulmón derecho, el foco de condensación conocido ha disminuido significativamente de tamaño, presenta algunas bronquiectasias y pequeñas imágenes cistoídeas, asociado a engrosamientos pleuroparenquimatosos. No se observa nuevos focos de condensación. Atelectasia parcial de los lóbulos inferiores. Moderado enfisema pulmonar de predominio centrolobulillar. Derrame pleural bilateral moderado, con densidad de agua, mayor a izquierda, a derecha presenta un pequeño componente intracisural; el derrame derecho es significativamente menor que en examen previo. Neumotórax loculado apical derecho, conocido, con pequeña extensión hacia las partes blandas la pared torácica anterolateral, en relación a trayecto de tubo antiguo. Grandes vasos mediastínicos permeables. Catéter yugular derecho con extremo distal en vena cava superior y catéter subclavio derecho con extremo distal en aurícula derecha. Corazón de tamaño conservado. Extensas calcificaciones en arterias coronarias. Adelgazamiento e imagen lineal hipodensa subendocàrdica septoapical en el izquierdo. No se observa derrame pericárdico significativo. Linfonodos mediastínicos menores de 10 milímetros. Sonda enteral avanzada a estómago. Signos de edema del tejido adiposo subcutáneo toracoabdominal.
IMPRESIÓN: Significativa disminución de tamaño del foco de condensación cavitado apical derecho. Moderado derrame pleural bilateral mayor a izquierda. Neumotórax loculado apical derecho. Enfisema pulmonar. Secuela isquémica apical en VI. Ateromatosis coronaria. Imagen endoluminal traqueal, que puede corresponder a secreciones o a desprendimiento mucoso.